Hallazgos: Tráquea y árbol bronquial principal permeables. No se observa focos de condensación. Moderado enfisema centrolobulillar de predominio en lóbulos superiores. Nodulillos periféricos centrolobulillares en lóbulos superiores, posiblemente reflejando bronquiolitis respiratoria en relación con hábito tabáquico. No se observan nódulos sospechosos, derrame pleural, ni neumotórax. Corazón de tamaño normal. No se observa derrame pericárdico. Grandes vasos mediastínicos de trayecto y calibre conservados. El tronco de la arteria pulmonar mide 22 mm. No se observa linfonodos mediastínicos aumentado de tamaño. Espondilosis dorsal. No se observa lesiones óseas agresivas. Clips quirúrgicos en lecho vesicular. Pequeño foco de adelgazamiento del parénquima renal a derecha, de aspecto cicatricial.
Impresión: Enfisema pulmonar.